TC de tórax

Hallazgos:
Vía aérea principal permeable. Engrosamiento reticular periférico, con tenue gradiente cefalocaudal, asociado a bronquiectasias y bronquiolectasias por tracción y áreas de vidrio esmerilado, con algunos lobulillos de atrapamiento aéreo y escasa panalización, sin progresión respecto a estudio previo. Focos de fibrosis peribroncovascular en los lóbulos superiores, también sin cambios significativos. No se observa focos de condensación ni nódulos pulmonares. Superficies pleurales y pericardio sin alteraciones. Dilatación del tronco de la arteria pulmonar, mide 31 mm. Aorta de calibre conservado, con placas de ateromatosis calcificada. Ateromatosis de troncos supraaórticos. Calcificaciones en planos valvulares aórtico y mitral y en arterias coronarias. Corazón de tamaño normal. No se observan linfonodos mediastínicos aumentados de tamaño. Pequeña hernia hiatal por deslizamiento. Fractura de cuerpo vertebral de T12, con compromiso del muro posterior, sin cambios respecto a estudio previo. Mayor compromiso esclerótico de la cabeza humeral izquierda, asociada tendinopatía cálcica y calcificaciones en el plano muscular. No se observan lesiones óseas de aspecto agresivo en el esqueleto torácico. Divertículos de colon sin signos de complicación. Nódulo sólido con calcificaciones puntiformes, bien delimitado, de aproximadamente 14 mm en la cara abdominal de la cúpula frénica derecha, que no ha variado.

Impresión:
Enfermedad pulmonar intersticial fibrosante, sin clara progresión respecto a estudio previo. Dilatación de la arteria pulmonar. Ateromatosis aortocoronaria. Fractura del cuerpo vertebral de T12 con compromiso del muro posterior.